INFORME DE TC DE TÓRAX
HALLAZGOS: Árbol traqueo-bronquial principal permeable, con algunas secreciones endoluminales traqueales. Pequeñas impactaciones mucosas en el bronquio subsegmentario del segmento lateral del lóbulo medio Moderado enfisema pulmonar sin cambios en comparación con estudio previo. Opacidad en banda del tercio del lóbulo superior derecho, compatible con una atelectasia o cicatriz, sin cambios. Persisten nódulos pulmonares, inferiores a 4 mm, sin variación. Finas opacidades lineales apicales bilaterales, sin cambios. Superficies pleurales y pericárdica sin alteraciones. Corazón de tamaño conservado. Persiste sin cambios la dilatación de la porción sinusal aórtica, asociado a calcificaciones del plano valvular. Aorta pulmonar de calibre conservado, mide 20 mm a nivel de su tronco. Linfonodos calcificados subcarinales, sin cambios. Esqueleto toráxico sin lesiones traumáticas ni sutitutivas.
IMPRESIÓN DIAGNÓSTICA: Moderado enfisema. Nódulos pulmonares, estables en tamaño.